Tomografía computada de tórax

Hallazgos:
Arbol tráqueo bronquial principal permeable. Leve engrosamiento bronquial de predominio en lóbulos inferiores, que a derecha se acompañan impactaciones mucosas y atelectasias subsegmentarias en lóbulo medio y lóbulo inferior derecho, asociadas a pequeñas opacidades en vidrio esmerilado adyacentes a los bronquios distales. No se observa imágenes de condensación ni nódulos mayores a 3 mm. Mínimo enfisema paraseptal bilateral. No se observan linfonodos mediastínicos aumentados de tamaño. Corazón de tamaño normal. Pericardio sin alteraciones. Grandes vasos mediastínicos de trayecto y calibre normal. No se observa derrame pleural. Fracturas de aspecto antiguo en arcos anteriores de las costillas 1º a 5º derechas. Prótesis mamarias y clips metálicos en región mamaria izquierda. Leve dilatación de la vía biliar y leve aerobilia. Hernia diafragmática posterior derecha con contenido adiposo.

Impresión:
Algunos signos inflamatorios bronquiales derechos. Mínimo enfisema pulmonar.